Hallazgos: Examen técnicamente adecuado, con buena opacificación de la arteria pulmonar y sus ramas. Defecto de llene central de la rama arterial para segmento lateral del lóbulo medio, de aspecto agudo. No se identifica otros defectos de llene el árbol arterial. Tronco de la arteria pulmonar de 29 mm de diámetro. Corazón aumentado de tamaño a expensas principalmente de las aurículas, con relación VD/VI < 1. Grandes vasos mediastínicos de calibre normal, elongados. Ateromatosis parcialmente calcificada de la aorta, coronarias y troncos supraaórticos. No se observa linfonodos mediastínicos aumentados de tamaño. Severo derrame pleural izquierdo, con colapso completo del pulmón ipsilateral. Leve derrame pleural derecho. No se observa derrame pericárdico. Tráquea y bronquios fuente permeables. Ocupación de los bronquios segmentarios izquierdos por contenido hipodenso asociados al colapso pulmonar descrito. Focos de condensación en el segmento posterior del lóbulo superior derecho y segmento superior del lóbulo inferior del mismo lado. Se identifica algunas otras opacidades de relleno alveolar peribroncovasculares periféricas en el lóbulo medio. Moderado enfisema paraseptal y centrolobulillar. Atelectasia parcial de segmentos basales posterioresderechos. Esqueleto torácico con disminución difusa de densidad sin lesiones infiltrativas evidentes. Fracturas por insuficiencia los cuerpos vertebrales D4, D7 y D8.
Impresión: Tromboembolismo pulmonar de rama segmentaria del lóbulo medio, de aspecto agudo y sin signos de sobrecarga ventricular. Severo derrame pleural izquierdo, con colapso completo del pulmón ipsilateral. Leve derrame pleural derecho. Focos de condensación en lóbulo superior e inferior derechos. Moderado enfisema pulmonar. Cardiomegalia a expensas principalmente de las aurículas. Ateromatosis aortocoronaria y de troncos supraaórticos. Osteopenia con fracturas por insuficiencia de cuerpos vertebrales del esqueleto dorsal.